INFORME DE TC DE TÓRAX
DESCRIPCIÓN DE HALLAZGOS: Árbol traqueo-bronquial principal permeable. No se observa imágenes de condensación. Nódulo paracisural izquierdo de 3 mm (imagen 90) sin cambios significativos. Superficies pleurales y pericardio sin alteraciones. Corazón de tamaño normal. Grandes vasos mediastínicos de trayecto y calibre normales. Leve ateromatosis calcificada aortica. Cambios quirúrgicos de cirugía de revascularización miocárdica. No se observan linfonodos mediastínicos aumentados de tamaño. Lesión esclerótica en aspecto anterior del cuerpo vertebral de T12 en relación a fenómenos de osteocondrosis. Suturas metálicas esternales.
IMPRESIÓN DIAGNÓSTICA: Nódulo paracisural izquierdo sin cambios. Leve ateromatosis aortica.